Informe de TC de tórax
Hallazgos: Árbol tráqueo bronquial principal permeable. Tenue opacidades centro lobulillares en vidrio esmerilado en ambos lóbulos superiores. Atelectasias subsegmentarias en el lóbulo medio, língula y ambos lóbulos inferiores. No se observan nódulos mayores a 4 mm. Superficies pleurales y pericardio sin alteraciones. Corazón aumentado de tamaño. Grandes vasos mediastínicos de calibre y trayecto normales, placas ateromatosas calcificadas en la aorta y los troncos supra aórticos. Linfonodos calcificados subcarinales e hiliares izquierdos. Esqueleto torácico sin lesiones óseas traumáticas ni destructivas.
Impresión diagnóstica: Tenues opacidades en vidrio esmerilado en ambos lóbulos superiores, probablemente pequeños focos inflamatorios - Infecciosos. Atelectasias subsegmentarias bilaterales según lo descrito. Cardiomegalia.